Tomografía computada de tórax

Hallazgos:
Tráquea y bronquios principales permeables. No se identifican imágenes de condensación ni nódulos pulmonares de aspecto sospechoso. Superficies pleurales y pericardio sin alteraciones. Grandes vasos mediastínicos de calibre y trayecto conservado. Placas parietales calcificadas en el cayado aórtico. Tronco vasculares supraaórticos permeables y de calibre normal. Corazón de tamaño normal. No se identifican adenopatías mediastínicas ni axilares. Esqueleto torácico sin lesiones de aspecto destructivo ni infiltrativo evidentes. Pequeña hernia hiatal.

Impresión:
Ateromatosis aórtica.